Descripción de hallazgos:
Vía aérea central permeable. Foco cuneiforme en vidrio esmerilado en el segmento superior del lóbulo inferior derecho compatible con contusión pulmonar. No se observan foco de condensación. Retículo subpleural de aspecto dependiente de ambas bases, de aspecto hipoventilatorio. Nódulo subsólido del segmento apical del lóbulo superior derecho de 4 mm (imagen 37). Superficies pleurales sin alteraciones. Corazón de tamaño normal. No se observa derrame pericárdico. Grandes vasos mediastínicos de trayecto calibre normal. No se observan adenopatías mediastínicas, hiliares ni axilares. Fracturas compresivas con acuñamiento anterior de los cuerpos vertebrales de T5 a T9, con mayor compromiso del cuerpo vertebral T8, el que presenta leve retrolistesis. Fracturas de aspecto agudo en el aspecto lateral del séptimo y octavo arcos costales izquierdos, con leve desplazamiento lateral del fragmento óseo distal menor a 2 mm. Pequeño hundimiento de la cortical del arco anterior de la segunda costilla izquierda compatible con fractura.

Impresión diagnóstica:
Foco de contusión pulmonar basal derecho. Fracturas compresivas con acuñamiento anterior de los cuerpos vertebrales T5-T9, con leve retrolistesis de T8. Fracturas de aspecto agudo del segundo, séptimo y octavo arco costal izquierdo.